Tomografía computada de tórax
Hallazgos: No se observan defectos de llene sugerentes de trombos en el árbol arterial pulmonar.. Arteria pulmonar a nivel de la bifurcación de calibre normal, mide 24 mm. Relación VD/VI menor a 1. Aorta de calibre y trayecto normal. No se observa dilataciones aneurismáticas, trombos murales ni flaps de disección. Artefactos de movimiento en aorta ascendente. Pequeñas placas de ateroma calcificadas a nivel del arco aórtico. Cardiomegalia a expensas de cavidades izquierdas. No se observa linfonodos mediastínicos aumentados de tamaño. Árbol tráqueo-bronquial principal permeable. Focos de relleno alveolar en segmento superior y basales de ambos lóbulos inferiores. Leve derrame pleural bilateral. Cambios degenerativos y aumento de la cifosis en columna dorsal Tornillos transpediculares en columna dorsal alta.
Impresión diagnóstica: Examen sin evidencia de tromboembolismo pulmonar. Focos de relleno alveolar en ambos lóbulos inferiores Leve derrame pleural bilateral. Cardiomegalia a expensas de cavidades izquierdas.